Informe de TC de tórax
Hallazgos: Vía aérea central permeable. Engrosamiento de las paredes bronquiales bilaterales. Marcado enfisema pulmonar centrolobulillar bilateral. Atelectasia cicatricial parcial en el lóbulo superior izquierdo, asociadas a bronquiectasias por tracción. No se observa imágenes de condensación. Areas de menor atenuación de distribución parcheada más evidente en el pulmón izquierdo que se asocia a menor vascularización en estas mismas zonas. Nódulos pulmonares bilaterales de entre 2 y 7 con gran parte de ellos calcificados. No se observa derrame pleural ni neumotórax. Grandes vasos mediastínicos de calibre conservados, con algunas placas parietales calcificadas aórticas. Corazón de tamaño normal. Calcificaciones en arterias coronarias. Linfonodos mediastínicos de tamaño normal. Hernia diafragmática posterior derecha con contenido adiposo. Pequeño nódulo hipodenso del lóbulo tiroideo izquierdo.
Impresión: Enfisema pulmonar. Cambios de aspecto cicatricial en el lóbulo superior izquierdo compatible con secuelas de TBC. Signos de bronquiolitis constrictiva. Ateromatosis cálcica aórtica y de arterias coronarias.